TC de tórax
Descripción de hallazgos: Arbol tráqueo bronquial principal permeable. Bandas atelectásicas en ambas bases pulmonares mayor a izquierda. No observo focos de condensación parenquimatosa, ni masas pulmonares. No observo derrame pleural. Neumotórax izquierdo de leve cuantía. Aorta y arteria pulmonar de calibre normal, placas ateromatosas calcificadas en el arco aórtico. Corazón de tamaño normal, no observo derrame pericárdico. Asa ascendida en ubicación retroesofágica, con adecuado realce parietal y sin evidencias de colecciones asociadas, presenta dos sondas en su interior, una que viene desde la boca y la segunda que tiene su extremo distal a nivel de la anastomosis proximal. La anastomosis entre el esófago proximal y el asa ascendida se ubica a nivel del opérculo torácico, observando numerosas burbujas de gas en los tejidos blandos vecinos, moderado neumomediastino y enfisema de partes blandas de la pared torácica y el cuello. Hacia distal del anastomosis el espacio retrotraqueal se ve ocupado por una imagen de contenido hidro-aéreo, de 13 cm. de diámetro y 8 cm. de extensión cráneo caudal, que pudiera corresponder a una colección hidroaérea . Discreto aumento de la densidad radiológica de las partes blandas del mediastino en el área subcarinal, de aspecto discretamente nodular, que pudiese corresponder a cambios postquirúrgicos, sin poder descartar la presencia de adenopatías.
Impresión: Control de esofagectomía l, con evidencias de una colección retrotraqueal caudal al punto de anastomosis que llega aproximadamente hasta el nivel del cayado de la vena ácigos. Fenómenos atelectásicos bibasales mayor a izquierda. Leve neumotórax izquierdo.